Tomografía computada de tórax
Descripción de hallazgos: Vía aérea principal permeable. No se observa focos de condensación ni nódulos pulmonares mayores de 4 mm. Pequeño nódulo de 2 mm en el segmento posterior del lóbulo superior derecho (imagen 160). No se observa derrame pleural. Grandes vasos del mediastino permeables y de calibre conservado. Corazón de tamaño normal. No se observa derrame pericárdico. Linfonodos mediastínicos de tamaño normal. No se observa adenopatías axilares. No se visualiza la glándula tiroides. Aumento de volumen y densidad de las partes blandas de la región cervical anterior en relación el lecho tiroideo, con aspecto de cambios postquirúrgicos, que determina disminución de calibre de la vena yugular interna izquierda, la que se encuentra permeable. Esqueleto torácico sin lesiones infiltrativas.
Impresión diagnóstica: Pequeño nódulo pulmonar del lóbulo superior derecho de naturaleza indeterminada.